Antecedentes clínicos: Neoplasia pulmonar operada en el lóbulo inferior derecho del año 2017. Se compara con tomografía de agosto de 2019.
Descripción de hallazgos: Cambios quirúrgicos de lobectomía inferior derecha. No se observan nódulos pulmonares sospechosos. Han aumentado las opacidades nodulares centrolobulillares peribronquiales, particularmente en el lóbulo superior derecho y en el lóbulo medio que se asocian algunos focos de aumento atenuación en vidrio esmerilado y leve relleno alveolar en el lóbulo superior derecho e inferior izquierdo. No se observa derrame pleural. Aorta torácica y arteria pulmonar de calibre conservado. Corazón normal. Linfonodos hiliares y mediastínicos sin variaciones. Esófago de grosor conservado. Estructura ósea sin lesiones destructivas o infiltrativas.
Impresión diagnóstica: Examen sin hallazgos sugerentes de recidiva o diseminación torácica. Signos de compromiso inflamatorio - Infeccioso de la vía aérea distal y peribronquial bilateral mayor a derecha.